TC DE TÓRAX
DESCRIPCIÓN DE HALLAZGOS: Se ha instalado un tubo de drenaje pleural derecho que ingresa por la región antero inferior y se ubica en la región posterior y basal de este hemitórax. Ha disminuido el derrame pleural y se ha agregado un neumotórax tabicado que se ubica en la región inferior. Moderado engrosamiento de las hojas pleurales. En el parénquima persiste la condensación y disminución de volumen del lóbulo inferior derecho, segmento posterior del lóbulo superior, de similares características. Ha aumentado el derrame pleural izquierdo, pero luego del uso de contraste endovenoso no se observa engrosamiento pleural. Leve condensación atelectásica asociada al derrame. Linfonodos mediastínicos levemente aumentados de tamaño, sin variaciones. Ateromatosis aórtica. Vía venosa con extremo en aurícula derecha. Enfisema subcutáneo derecho.